TC de tórax
Hallazgos: Examen técnicamente adecuado, con buena opacificación de la arteria pulmonar y sus ramas. No se observan defectos de llene en el árbol arterial pulmonar compatibles con trombos. Tronco de la arteria pulmonar de 23 mm de diámetro. Cámaras cardiacas de tamaño conservado, con relación VD/VI < 1. Grandes vasos mediastínicos de calibre conservado. Placas ateromatosas en arco aórtico. No se observan linfonodos mediastínicos aumentados de tamaño. Linfonodos prevascular de hasta 7 mm, inespecíficos. No se observa derrame pleural. Pericardio sin alteraciones. Árbol traqueo-bronquial principal permeable. Bronquiectasias en lóbulos inferiores y en língula. No se observan imágenes de condensación. Bandas atelectásicas bibasales, en língula y en ápice pulmonar izquierdo. Nódulo pulmonar sólido de 14 mm en el segmento anterior del lóbulo superior derecho (imagen 125). No se observan otros nódulos pulmonares mayores de 5 mm. Esqueleto torácico sin lesiones de aspecto infiltrativo evidentes. Cambios degenerativos en columna dorsal. Hernia hiatal por deslizamiento.
Impresión diagnóstica: Examen sin evidencias de tromboembolismo pulmonar. Nódulo pulmonar derecho de naturaleza indeterminada. Bronquiectasias bibasales y en língula. Ateromatosis aórtica. Hernia hiatal.